TC DE TÓRAX

HALLAZGOS:
Árbol traqueo-bronquial principal permeable. Se aprecian dos pequeños nódulos pulmonares de 2 mm. Uno en lóbulo medio (imagen 216) y otro calcificado en LSD (imagen 79), este último sin significado patológico. Enfisema centrolobulillar y paraseptal bilateral de predominio apical. Pequeñas bandas atelectásicas lineales bibasales. No se observa imágenes de condensación. Superficies pleurales y pericardio sin alteraciones. Corazón de tamaño normal. Placa ateromatosa blanda con pequeña ulceración en el aspecto lateral izquierdo del origen de la subclavia izquierda. Grandes vasos mediastínicos de trayecto y calibre normales. No se observan linfonodos mediastínicos aumentados de tamaño. Esqueleto torácico sin lesiones destructivas o infiltrativas.

IMPRESIÓN:
Examen sin evidencia metástasis pulmonares. Pequeño nódulo pulmonar en lóbulo medio inespecífico. Enfisema centrolobulillar y paraseptal bilateral de predominio apical. Aterosclerosis aórtica y de troncos supraaórticos.